Hallazgos:
Masa con densidad de partes blandas en mediastino anterior, lateralizado a derecha, de 3 cm de diámetro. No se observa calcificaciones en su espesor . Contacta ampliamente con el pericardio, aunque sin evidencias de invasión hacia el tejido adiposo epicárdico.. No invade estructuras vasculares mediastínicas. Imágenes de enfisema centrolobulillar en ambos lóbulos superiores y en menor grado en lóbulos inferiores. Nódulo periférico de 4 mm de diámetro en el segmento anterior de lóbulo superior derecho. Nódulo adosado a la superficie pleural en el segmento basal anterior del lóbulo inferior derecho, de aproximadamente 6 mm de diámetro. Nódulo periférico de 2 mm de diámetro en el segmento basal lateral del lóbulo inferior izquierda. Bandas cicatriciales en el segmento ápico posterior del lóbulo superior izquierdo, con algunas bronquiectasias por tracción. Cámaras cardíacas de tamaño normal. Placas calcificadas en aorta y arterias coronarias.

Impresión:
Masa del mediastino anterior, compatible con timoma. Enfisema pulmonar. Pequeños nódulos pulmonares de naturaleza indeterminada. Ateromatosis calcica aortica y coronaria.